HALLAZGOS: Vía aérea principal permeable. Opacidades pulmonares en vidrio esmerilado, bilaterales, en los segmentos pulmonares de apoyo, que impresionan más bien hipoventilatorios en contexto de contusión pulmonar. Derrame pleural laminar izquierdo. No se observa neumotórax. Grandes vasos mediastínicos de calibre y trayecto conservados, con algunas placas de ateroma aórticas. Corazón de tamaño conservado. Linfonodos mediastínicos de tamaño normal. Várices esófago-gástricas. Fractura del según arco costal anterior derecho de aspecto antiguo. Fracturas no desplazadas del segundo al sexto arco costal anterior izquierdo. Colapso del cuerpo vertebral T9, sin retropulsión significativa.
IMPRESIÓN: Fracturas costales izquierdas no desplazadas. Fractura de cuerpo vertebral T9. Derrame pleural laminar izquierdo. Ateromatosis cálcica aórtica. Várices esófago gástricas.